Informe de TC de tórax

Descripción de hallazgos:
Traquea y bronquios permeables, de calibre normal. Enfisema pulmonar centro lobulillar y paraseptal bilateral, más destacado en el lóbulo inferior derecho. No se observan focos de condensación ni nódulos mayores de 3 mm. En las regiones superiores de ambos pulmones se observa engrosamiento pleural asociado a imágenes reticulares y retráctiles especialmente en las regiones apicales. Grandes vasos de trayecto y calibre conservados. Arteriosclerosis aórtica. Corazón de tamaño normal. Pericardio sin alteraciones. Linfonodos hiliares levemente aumentados de tamaño. Linfonodos paratraqueal superior izquierdo de 13 mm. Linfonodos calcificados. Esófago con aire y contenido líquido en su interior, sin evidencia de engrosamientos parietales. Pequeña hernia hiatal.

Impresión:
Enfisema pulmonar. Hallazgos de fibrosis en los lóbulos superiores que puede estar en el contexto de una fibroelastosis pleuropulmonar. Linfonodos hiliares y mediastínicos levemente aumentados de tamaño. Arteriosclerosis aórtica.